Tomografía computada de tórax
Hallazgos: Árbol traqueo bronquial principal permeable. En parénquima pulmonar se advierte un enfisema leve, distribución preferente paraseptal y en lóbulos superiores. No se observa condensación ni lesiones quísticas pulmonares. Esófago torácico de caracteres normales. Aorta y arteria pulmonar de calibre normal. Corazón de tamaño normal. No hay derrame pericárdico.
Impresión: Enfisema pulmonar de carácter leve.